Informe de TC de tórax
Hallazgos: Examen limitado por artefacto de movimiento de la paciente. Árbol traqueo-bronquial principal permeable. Pulmones hipoinsuflados, sin imágenes de condensación ni nódulos. Atelectasia parcial de los segmentos basales bilateral. Bandas densas apicales de aspecto residual. Superficies pleurales y pericardio sin alteraciones. Corazón de tamaño normal. Grandes vasos mediastínicos de trayecto y calibre normales. Adenopatías paratraqueal inferior derecha y subcarinales que miden hasta 17 mm. Masas tiroideas bilaterales, hipodensas, multilobuladas, que miden 2 x 3 x 5 cm a derecha y 2 x 2 x 3 cm a izquierda.
Impresión: Atelectasia parcial de los segmentos basales bilateral. Adenopatías paratraqueal inferior derecha y subcarinales. Masas tiroideas bilaterales, de mayor tamaño a derecha.